Informe de TC de tórax

Descripción de hallazgos:
Aorta ascendente y arco de calibre normal. A nivel del istmo aórtico hay signos de reparación quirúrgica de coartación caracterizado por dos pequeñas dilataciones saculares, no mayores de 1 cm con calcificación de su pared, no se observa área de estenosis y el calibre mínimo de la aorta a este nivel alcanza los 2 cm. La aorta ascendente presenta placas ateromatosas calcificadas, sin áreas de disminución de calibre ni otras alteraciones parietales. Los troncos supraaórticos son de calibre y trayecto normal, sin alteraciones parietales. A nivel abdominal se alcanza a visualizar la arteria mesentérica superior, tronco celiaco y ambas renales, de calibre normal. No observo circulación colateral, en particular en las arterias mamarias internas son finas. Arteria pulmonar de calibre normal. No se observa adenopatías mediastínicas. Corazón de tamaño normal. No hay alteraciones pericárdicas. No observo derrame pleural. Se observa interrupción de los arcos posteriores de la 4° y 5° costillas a izquierda, probablemente cambios post quirúrgicos.

Impresión diagnóstica:
Control de coartación aórtica operada, sin evidencias de estenosis actual, existiendo dos pequeñas áreas de dilatación calcificada a nivel del istmo aórtico, probablemente secuela post quirúrgica.